Informe de TC de tórax

Hallazgos:
Aorta torácica permeable, con algunas placas de ateroma parietales parcialmente calcificadas, no presenta flap de disección, hematomas parietales ni cambios inflamatorios. Mínima dilatación de la región del istmo aórtico, mide 30 mm, restantes segmentos de calibre normal. Orígenes de los troncos supraaórticos permeables y de calibre normal. Tronco arterial pulmonar de calibre normal, sin trombos en sus ramas principales. Corazón de tamaño normal, sin derrame pericárdico. Extensas calcificaciones en arterias coronarias. No se observa adenopatías ni derrame pleural. Vía aérea principal permeable. No se observan focos de condensación ni nódulos pulmonares sospechosos. Leve enfisema pulmonar de predominio paraseptal. Secuelas de fracturas costales anteriores a derecha. No se identifica lesiones óseas infiltrativas.

Impresión:
Sin evidencias de síndrome aórtico agudo. Ateromatosis aortocoronaria. Leve enfisema pulmonar.